TC de tórax
Hallazgos: La aorta torácica presenta moderado ateroma, caracterizado por placas calcificadas en el arco y segmento descendente de superficie lisa. Corazón de tamaño en límites normales. Calcificaciones en arteria coronaria descendente anterior. Valoración del parénquima pulmonar limitada por artefacto de movimiento respiratorio, en estas condiciones se verifica tráquea y bronquios principales permeables de calibre normal. Atenuación del parénquima pulmonar en vidrio esmerilado, que podría ser atribuido a hipoinsuflación, en estas condiciones no se reconoce áreas de consolidación ni signos categóricos de enfermedad pulmonar intersticial. Atelectasias subsegmentarias en ambas bases. Derrame pleural bilateral de leve cuantía sin realce de las hojas pleurales. No observo adenopatías en hilios pulmonares, adenopatía aortopulmonar de 10 mm. No observo lesiones óseas destructivas. Sonda enteral por esófago torácico en extremo distal dirigido al abdomen. Vía venosa yugular derecha con extremo distal en vena cava superior. No observo neumotórax ni neumomediastino.